Antecedentes clínicos:
Metástasis de primario incierto.

Hallazgos:
Lesiones nodulares excavadas de lóbulo superior izquierdo y el lóbulo inferior derecho no presentan cambios al comparar con estudio previo. Las opacidades en vidrio esmerilado descritas en el lóbulo inferior izquierdo han evolucionado a lesiones nodulares con atenuación en vidrio esmerilado y otras de mayor densidad que predominan en la región centrolobulillar y de mayor extensión que en el estudio anterior. Escasos focos de relleno alveolar periféricos adyacentes a la superficie diafragmática. Han aparecido también opacidades nodulares peribronquiales en el lóbulo superior derecho, algunas densa de morfología irregular, la mayor de ellas de 12 mm. Escasas opacidades en vidrio esmerilado en la língula. Superficies pleurales normales. Aorta torácica y arteria pulmonar de calibre conservado. Corazón sin cambios. Linfonodos mediastínicos e hiliares de tamaño normal. Estructura ósea sin lesiones.

Impresión:
Lesiones nodulares excavadas del lóbulo superior izquierdo y lóbulo inferior derecho sin cambios. Aparición de numerosas imágenes nodulares centrolobulillares y peribronquiales en el lóbulo superior derecho y lóbulo inferior izquierdo. Dado su distribución y características parece más probable una enfermedad inflamatoria - Infecciosa Se sugiere controlar